Informe de TC de tórax

Descripción de hallazgos:
Árbol traqueo-bronquial principal permeable. Se observa opacidades en vidrio esmerilado de distribución bilateral, parcheadas, asociadas a focos de condensación múltiples, también bilaterales, el mayor en el área perihiliar y retrocardiaca izquierda, que como primera posibilidad puede corresponder a etiología infecciosa, considerar oportunista. Superficies pleurales y pericardio sin alteraciones. Corazón de tamaño normal. No se observan linfonodos mediastínicos aumentados de tamaño en este estudio sin contraste. Esqueleto torácico sin lesiones.

Impresión:
Opacidades y focos de condensación bilaterales, que como primera posibilidad pueden corresponder a etiología infecciosa. Considerar infección oportunista, en particular p.jiroveci.